TOMOGRAFÍA COMPUTADA DE TÓRAX

HALLAZGOS:
Vía aérea principal permeable. No se observa imágenes de condensación. Fina densidad lineal del vértice pulmonar derecho de aspecto residual. Pequeños nódulos pulmonares bilaterales, el mayor de 5 mm en el segmento basal lateral del lóbulo inferior izquierdo. No se observa derrame pleural ni neumotórax. Grandes vasos mediastínicos de trayecto y calibre normales. Corazón de tamaño normal. Nódulo sólido de 10 mm en el pericardio a derecha. Linfonodos hiliares y mediastínicos de tamaño normal. Imagen quística hepática derecha de 11 mm.

IMPRESIÓN:
Nódulos pulmonares bilaterales de naturaleza indeterminada. Nódulo sólido pericárdico, inespecífico.